TC de tórax
Descripción de hallazgos: Árbol tráqueo-bronquial principal permeable. Pulmones bien insuflados, sin imágenes de nódulos. Condensación periférica en segmento basal anteromedial del LII de 35 X 28 mm, con broncograma aéreo, y áreas pequeñas de disminución de la densidad, sin cavitación, al comparar con estudio previo es de menor tamaño. No se observa derrame pleural. Grandes vasos mediastínicos de trayecto y calibre normal. Tronco de arteria pulmonar mide 22 mm. No se observa linfonodos mediastínicos aumentados de tamaño. Sólo linfonodos de 5 mm en región paracardíaca, al comparar con estudio previo hay marcada disminución de tamaño de los ganglios mediastinicos. Corazón de tamaño normal.
Impresión: Control de lesión pulmonar de LII, que es de menor tamaño que en estudio previo, también han disminuido ganglios mediastínicos, lo que sugiere neumonia necrotizante en evolución, no se demostró cavitación.